Tomografía computada de tórax
Hallazgos: Defecto de llene en arterias para el lóbulo medio, ambos lóbulos inferiores y lóbulo superior izquierdo, compatible con tromboembolismo. El tronco de la arteria pulmonar principal mide 20 mm. Corazón de tamaño normal. Leve dilatación de las cavidades derechas, sin embargo la relacion ventrículo derecho - ventrículo izquierdo es menor de 1. Aorta torácica de calibre conservado. Discreta cantidad de líquido pericárdico. Linfonodos hiliares y mediastínicos de tamaño normal. En ambos lóbulos inferiores y la língula se observan focos de condensación periféricos que corresponden a focos de infarto o hemorragia pulmonar, secundaria al tromboembolismo. Hay un pequeño foco también en el lóbulo medio.
Impresión: Tromboembolismo pulmonar. Focos de condensación bilateral que corresponden a infartos y/o hemorragia pulmonar.